TOMOGRAFÍA COMPUTADA DE TÓRAX
DESCRIPCIÓN DE HALLAZGOS: Tráquea y bronquio fuente derecho permeables, hay oclusión por material hipodenso del bronquio fuente izquierdo, posiblemente un tapón mucoso. El pulmón izquierdo presenta atelectasia completa, con broncograma mucoso, sin embargo existe un área tumefacta e hipodensa comprometiendo su segmento basal medial, que mide aproximadamente 3 cm sugerente de una masa pulmonar subyacente. Derrame pleural izquierdo de leve cuantía sin realce de las hojas pleurales ni evidencia de encapsulamiento. Aorta torácica de calibre normal con abundante ateromatosis calcificada del arco. Arteria pulmonar de calibre conservado. Corazón globalmente aumentado de tamaño, desviado hacia la izquierda, no hay alteraciones pericárdicas. El campo pulmonar derecho presenta opacidades atelectásicas, sin nódulos ni masas sospechosas. No observo neumotórax. Sonda enteral por esófago torácico con extremo distal dirigido hacia el abdomen. Acentuados cambios degenerativos de la columna dorsal.
IMPRESIÓN: Atelectasia total del pulmón izquierdo con imagen sugerente de un tapón mucoso endobronquial. En el espesor de la atelectasia se advierte un área que puede corresponder a una masa pulmonar subyacente. Leve derrame pleural izquierdo. Cardiomegalia global. Ateromatosis del arco aórtico.